Hallazgos:
Vía aérea central permeable. Pulmones adecuadamente insuflados, nódulos calcificados en lóbulo superior derecho y lóbulo medio, asociado a ganglios hiliares derechos calcificados, de aspecto residual. Nódulo de 5 mm en el lóbulo inferior izquierdo (imagen 241) con características de linfonodo. No observo alteraciones de la pleura, ni el pericardio. Corazón de tamaño normal, leve calcificación de la válvula aórtica. Catéter de derivación por el tejido celular subcutáneo de la pared torácica anterior derecha. Mínima cantidad de líquido pleural en plano cisural a derecha. No observo lesión ósea destructiva torácica.

Impresión:
Sin evidencia de diseminación torácica. Secuelas de infección granulomatosa en pulmón derecho. Nódulo pulmonar basal izquierdo de aspecto benigno. Ateromatosis cálcica aórtica y coronaria, incipiente esclerosis cálcica de la válvula aórtica.